Informe de TC de tórax

Descripción de hallazgos:
Árbol traqueo-bronquial principal permeable. Engrosamiento de las paredes bronquiales. Bandas atelectásicas bibasales. Enfisema severo centrolobulillar y paraseptal. Persiste la opacidad nodular focal irregular del segmento apicoposterior del LSI de 14 mm, sin cambios (imagen 46). Los nódulos con calcificaciones centrales del lóbulo superior derecho no han variado de tamaño, se observa algunas bandas retráctiles adyacentes a uno de los nódulos (imagen 97). Derrame pleural derecho leve sin cambios. Leve engrosamiento pleural superior derecho. Persiste el leve derrame pericárdico. Corazón de tamaño normal. Calcificaciones en válvula aortica. Grandes vasos mediastínicos de trayecto y calibre normales. Ateromatosis calcificada aortica y coronaria. No se observa linfonodos mediastínicos mayores de 10 mm de diámetro, hay algunos calcificados. Linfonodo retrocrural derecho de 8 mm. Tiroides heterogénea y aumentada de tamaño con múltiples nódulos hipodensos, sin cambios significativos. Esqueleto torácico sin lesiones traumáticas ni infiltrativas evidentes.. Nódulo suprarrenal izquierdo de 23 mm con caracteres de adenoma, estable.

Impresión:
Derrame pleural leve derecho. Severo enfisema pulmonar. Opacidades nodulares en lóbulos superiores, sin cambios. Leve derrame pericárdico. Ateromatosis calcificada aortica y coronarias. Bocio nodular. Adenoma suprarrenal izquierdo.